TC de tórax
Hallazgos: Árbol tráqueo bronquial principal permeable. No se observa focos de condensación. Nódulo de 3 mm en el lóbulo medio, sin cambios (imagen 124). No se observa otros nódulos de reciente aparición. Superficies pleurales lisas. No se observa derrame pleural. Corazón de tamaño normal. Catéter venoso central yugular derecho con extremo distal en vena cava superior. Disminución de calibre de la vena cava superior intrapericárdica, sin trombos, determina reflujo de contraste a las venas ácigos y hemiácigos. Restantes vasos del mediastino de calibre normal, permeables. Ateromatosis aórtica. Linfonodos mediastínicos de tamaño normal. Esqueleto torácico sin alteraciones significativas.
Impresión: Pequeño nódulo del lóbulo medio, sin cambios. Ateromatosis aórtica.